Antecedentes clínicos: Insuficiencia respiratoria aguda. VIH en tratamiento. Toxoplasma en tratamiento. Citomegalovirus.
Hallazgos: En el territorio vascular pulmonar no se observan defectos de llene que sugieran trombos. El tronco de la arteria pulmonar de calibre conservado. Corazón de tamaño normal, sin signos de sobrecarga derecha. Leve derrame pericárdico sin variación significativa. Aorta de trayecto y calibre conservado. Linfonodos hiliares y mediastínicos de tamaño normal. Vía venosa en vena cava superior. Cánula traqueal bien situado. Engrosamiento difuso de septos interlobulillares y de paredes bronquiales que no estaba presente en estudio anterior. Persisten las opacidades centrolobulillares de predominio en los lóbulos inferiores y focos de relleno alveolar posteriores. Derrame pleural marginal bilateral. Sonda enteral avanzada al lumen gástrico. Estructura ósea sin lesiones destructivas o infiltrativas.
Impresión diagnóstica: Examen sin evidencia de tromboembolismo pulmonar. Persistencia de las opacidades centrolobulillares y relleno alveolar compatible con un compromiso infeccioso. Signos de edema pulmonar.